Hallazgos:
El nódulo que se controla en el segmento más posterior del lóbulo inferior izquierdo persiste de similares características bi lobulado, con un diámetro máximo 11 mm, no calcificado, sin variaciones respecto a controles previos. Persisten también los nódulos inferiores a 5 mm, en lóbulo superior derecho y los nódulos calcificados, no han aparecido nuevos nódulos. Persiste tenue compromiso intersticial caracterizado por una opacidad reticular intra lobulillar, de predominio periférico sin panalización. No se observa derrame pleural. Árbol tráqueo bronquial principal permeable. Escasas imágenes de secreciones en lúmen traqueal que se modificaron con la tos. Silueta cardiaca de tamaño normal. Derrame pericárdico laminar. No se observa lesiones óseas. Dilatación esofágica difusa.

Impresión diagnóstica:
Control de nódulo pulmonar, estable en cuanto a su tamaño. Resto de nódulos pulmonares no ha presentado lesiones significativas. Leve compromiso intersticial y dilatación esofágica, sin variación.